TC de tórax

Hallazgos:
Aorta torácica de calibre y trayecto conservado en todos sus segmentos. No se observan hematomas murales, flaps de disección, áreas de estenosis ni dilataciones aneurismáticas. Cámaras cardiacas de tamaño normal. Leve derrame pericárdico. Tronco de la arteria pulmonar de 23 mm de diámetro. Linfonodos mediastínicos de tamaño normal. Superficies pleurales sin alteraciones. No se observa derrame pleural Árbol traqueo-bronquial principal permeable. No se observan imágenes de condensación. Pequeños nódulos pulmonares bilaterales, todos menores a 4 mm. Fractura del aspecto posterior del 11° y 12° arco costal derecho. Rotura traumática en la mitad inferior del bazo, con colección de aproximadamente 11.3 cm de diámetro mayor, que presenta áreas espontáneamente densas. En fase angiográfica se observa extravación del medio de contraste. Monorreno derecho. Moderado hemoperitoneo. Hígado de tamaño normal, sin lesiones. Riñones de tamaño normal, con quistes corticales. Ateromatosis aórtica y estenosis de arteria iliaca interna izquierda.

Impresión diagnóstica:
Rotura traumática esplénica con hematoma esplénico y periesplénico, con signos de sangrado activo y moderado hemoperitoneo. Fractura del aspecto posterior del 11° y 12° arco costal derecho. Monorreno derecho.